Hallazgos:
Árbol tráqueo-bronquial principal permeable. No se observan imágenes de condensación. En el pulmón derecho se observa un nódulo de 3 mm en el lóbulo superior (imagen 46) y otro de 2 mm en el lóbulo inferior (imagen 62). Pleura y pericardio sin alteraciones. Grandes vasos mediastínicos de trayecto y calibre normal. No se observan linfonodos mediastínicos aumentados de tamaño. Corazón de tamaño normal. No se observan lesiones óseas traumáticas ni destructivas. Espondilosis dorsal.

Impresión:
Pequeños nódulos pulmonares, con mayor probabilidad benignos.